Hallazgos: Vía aérea principal permeable. Finas opacidades reticulares pulmonares periféricas bilaterales, algo mayores en la bases, asociadas a algunas bronquiolectasias por tracción y bandas parenquimatosas subpleurales, compatibles con enfermedad intersticial pulmonar, que no muestran variaciones significativas respecto a examen previo. No se observa panal. No se observa condensaciones. Nódulo calcificado de 5 mm en el segmento ápico-posterior del lóbulo superior izquierdo, benigno. No se observa nódulos pulmonares sospechosos. No se observan engrosamiento ni derrame pleural. Corazón de tamaño normal. Derrame pericárdico leve, sin cambios. Calcificaciones coronarias. Grandes vasos mediastínicos de calibre normal. No se identifica adenopatías hiliares ni mediastínicas. Esófago de calibre normal. Espondilosis y discopatías degenerativas multisegmentarias.
Impresión: Signos de enfermedad pulmonar intersticial leve, que puede estar en el contexto de colagenopatía de base, estable desde 2011. Derrame pericárdico leve. Ateromatosis coronaria.